Informe de TC de tórax
Hallazgos: Árbol traqueo-bronquial principal permeable. No se observa imágenes de condensación. Persisten algunos nódulos pulmonares de hasta 7 mm a derecha y 6 mm a izquierda, sin variaciones significativas. Ha aparecido un nódulo sólido de 7 mm en el segmento superior del lóbulo inferior izquierdo (imagen 157, serie 2). Extenso enfisema de predominio centrolobulillar. Quiste pulmonar de 3,5 cm en el segmento basal lateral de lóbulo inferior izquierdo, sin variaciones significativas. Leve aumento de las áreas de retículo subpleural, con panalización en ambas bases y bronquiolectasias por tracción. Superficies pleurales y pericardio sin alteraciones. Corazón de tamaño normal. Calcificación lineal en relación a músculo papilar del VI. Grandes vasos mediastínicos de trayecto y calibre normales. Ateromatosis cálcica aortica. No se observa linfonodos mediastínicos aumentados de tamaño. Esqueleto torácico sin lesiones traumáticas ni destructivas. Foco enostosis escapular derecho. Nódulos tiroideos hipodenso tiroideos, el mayor en lóbulo izquierdo de 9 mm. Cálculos calcificados en el lumen vesicular. Calcificación de 3 mm en el seno renal izquierdo.
Impresión: Severo enfisema pulmonar asociado a enfermedad pulmonar intersticial fibrosante, con leve progresión de la fibrosis. Nódulos pulmonares bilaterales, uno del lóbulo inferior izquierdo no presente en examen previo. Nódulos tiroideos. Ateromatosis cálcica aortica. Colelitiasis. Nefrolitiasis izquierda no obstructiva.